Informe de TC de tórax
Descripción de hallazgos: Tráquea y bronquios centrales, permeables, sin lesiones endoluminales. Con respecto al estudio previo han disminuido significativamente las opacidades descritas en los lóbulos superiores. Tenue opacidad en vidrio esmerilado de predominio en lóbulo superior y asociado a discreto engrosamiento de septos inter lobulillares, que pudiera reflejar edema pulmonar. Opacidades pulmonares en banda en los lóbulos inferiores, que no han variado respecto a estudio previo. Leve derrame pleural bilateral, asociado a atelectasia pasiva de segmentos posteriores de ambos lóbulos inferiores, de aspecto hipo ventilatorio. Cardiomegalia global severa asociada a calcificaciones en arterias coronarias. No observo adenopatías mediastínicas. Pericardio fino y sin derrame.
Impresión: Disminución de las opacidades pulmonares de lóbulos superiores, respecto al estudio previo. Se han hecho evidentes signos de edema pulmonar intersticial y leve derrame pleural bilateral. Cardiomegalia que impresiona de mayor cuantía que en estudio previo.